TC de tórax

Hallazgos:
Tráquea y bronquios principales permeables. Engrosamiento bronquial difuso. No se observan imágenes de condensación ni nódulos sospechosos. Nódulos calcificados benignos. Atelectasia parcial del lóbulo medio, con algunas calcificaciones, de aspecto cicatricial.. Se identifican otras finas bandas atelectásicas en língula y en lóbulos inferiores. Extenso enfisema centroacinar y paraseptal de predominio en lóbulos superiores. Pericardio sin alteraciones. No se observa derrame pleural. Grandes vasos mediastínicos de trayecto conservados. Placas ateromatosas calcificadas en arco de la aorta y porción descendente. Vena pulmonar superior derecha prominente. Dilatación de la aurícula izquierda. Calcificaciones en el plano valvular aórtico y mitral No se identifican linfonodos mediastínicos aumentado de tamaño. Contorno convexo del hilio derecho que puede corresponder a adenopatía. Esqueleto torácico sin lesiones infiltrativas ni destructivas evidentes.

Impresión diagnóstica:
Extenso enfisema pulmonar. Dilatación aurícular izquierda. Ateromatosis aórtica.